Informe de TC de tórax
Descripción de hallazgos: Tráquea, árbol bronquial principal derecho y del lóbulo superior izquierdo permeable, con secreciones en su lumen. Grandes vasos mediastínicos de trayecto y calibre normales, con placas de ateroma calcificadas en aorta y troncos supraaórticos. Engrosamiento septal y del intersticio peribronquial, especialmente hacia las bases, asociado a opacidades en vidrio esmerilado difusas bilaterales. Extenso derrame pleural izquierdo y leve a derecha. Calcificaciones pleurales derechas. Foco de condensación que compromete el lóbulo inferior del pulmón a izquierda y el segmento apicoposterior del lóbulo superior. No se observa linfonodos mediastínicos aumentados de tamaño. Corazón aumentado de tamaño. Sonda enteral con extremo infradiafragmático. Catéter subclavio derecho con extremo en vena cava superior. Fractura del noveno arco posterior derecho.
Impresión diagnóstica: Signos de edema pulmonar con extenso derrame pleural izquierdo y leve a derecha y foco de condensación atelectásico izquierdo. Cardiomegalia. Ateromatosis cálcica aórtica y de troncos supraaórticos.